Hallazgos:
Tráquea y bronquios principales permeables de calibre normales. Pulmones de volumen y arquitectura normal, leve opacidades centro lobulillares en lóbulos superiores sugerente de bronquiolitis respiratoria. Nódulo subpleural de 4 mm en segmento anterior de lóbulo superior derecho (imagen 44). No observo adenopatías mediastínicas, corazón y grandes vasos de calibre y trayecto normal. No observo derrame pericárdico.

Impresión diagnóstica:
Pequeño nódulo pulmonar de aspecto indeterminado. Leves opacidades en lóbulos superiores sugerentes de bronquiolitis respiratoria.